TC de tórax
Antecedentes: Condensaciones múltiples. Sospecha de hemorragia alveolar. Se dispone de de tomografía de tórax del 22-06-15 para comparar.
Hallazgos: Árbol traqueo-bronquial principal permeable. Tubo endotraqueal con extremo distal a 4 cm de la carina. Han aparecido extensas áreas de opacidades en vidrio esmerilado, que comprometen ambos campos pulmonares, principalmente los lóbulos superiores, lóbulo medio y segmento apical del lóbulo inferior derecho, asociado a engrosamiento septal de predominio en lóbulos superiores.Hay pequeños focos de condensación y algunas opacidades de aspecto nodular de contornos mal definidos. Leve derrame pleural bilateral y atelectasias subsegmentáreas bibasales. No se observan nódulos pulmonares sospechosos. Corazón de tamaño normal. Grandes vasos del mediastino de trayecto y calibre conservado. No se observan linfonodos mediastínicos aumentados de tamaño. Ascenso del hemidiafragma derecho. Ascitis de menor cuantía que en estudio previo. Sonda enteral con extremo distal en duodeno. Catéter venoso central derecho, con extremo distal en vena cava superior.
Impresión: Los hallazgos descritos en ambos pulmones podrían estar en el contexto de una hemorragia alveolar difusa. Correlacionar con antecedentes clínicos. Controlar. Leve derrame pleural bilateral.